DESCRIPCIÓN DE HALLAZGOS:
Árbol tráqueo-bronquial principal permeable. Derrame pleural bilateral de leve a moderada cuantía, mayor a izquierda, asociado a condensación - atelectasia de ambas bases pulmonares Neumotórax derecho leve. Drenaje insinuado en cavidad pleural derecho con su extremo distal en cisura mayor. Drenaje pleural izquierdo con su extremo distal en ubicación paravertebral, medial al tercio superior del riñon ipsilateral No se observa linfonodos mediastínicos aumentados de tamaño. Corazón de tamaño normal. Grandes vasos mediastínicos de trayecto y calibre normal. Vía venosa central derecha con su extremo distal en vena cava superior. Aumento de calibre de la porción torácica del esófago, con contenido líquido. Hernia hiatal. Sonda enteral avanzada hasta duodeno Colección con densidad hemática en relación a sitio de ingreso de drenaje pleural izquierdo, de hasta 14 mm de espesor.

IMPRESIÓN:
Derrame pleural bilateral mayor a izquierda asociado a condensación - atelectasia bi basal. Neumotórax derecho leve. Drenaje pleural derecho a nivel de cisura mayor. Drenaje pleural izquierdo con su extremo distal paravertebral Hematoma pared torácica izquierda.